TC de tórax

Hallazgos:
Tráquea y bronquios principales permeables. Pulmones bien insuflados, no se identifican imágenes de condensación. Pequeños nódulos pulmonares bilaterales menores de 3 mm de diámetro (6). No se identifica adenopatías mediastínicas. Vasos mediastínicos y supra-aórticos de trayecto y calibre conservado con tenues calcificaciones a nivel del cayado de la aorta. No se identifica derrame pleural ni pericárdico. Corazón aumentado de tamaño con paredes del ventrículo izquierdo engrosadas. Esqueleto torácico sin alteraciones visibles.

Impresión:
Pequeño nódulos pulmonares de aspecto indeterminado.